Hallazgos:
Árbol traqueo-bronquial principal permeable. Pulmones adecuadamente insuflados, no se observa imágenes de condensación. Algunas opacidades reticulares periféricas bilaterales. No se observan bronquiectasias por tracción o panalización. Tenue opacidad en vidrio esmerilado en LSI. Leves cambios fibrosos basales derecho en relación a la presencia de osteofitos a este nivel. Nódulo sólido de 3 mm en segmento lateral del LM (imagen 128) y nódulo de 5 mm en segmento lingular (imagen 134). Linfonodo intraparenquimatoso paracisural derecho. Superficies pleurales y pericardio sin alteraciones. Corazón de tamaño normal. Gruesas calcificaciones en la válvula aórtica. Grandes vasos mediastínicos de trayecto y calibre normales. El tronco de la arteria pulmonar mide 30 mm. Ateromatosis aortica. Se observa linfonodo paratraqueal bajo aumentado de tamaño, mide 11 mm. Pequeño nódulo tiroideo izquierdo de 6 mm. Esqueleto torácico sin lesiones traumáticas ni infiltrativas evidentes. Espondilosis dorsal. Pequeña hernia diafragmática posterior izquierda con contenido adiposo.

Impresión:
Leve reticulado subpleural bilateral que sugiere una enfermedad pulmonar intersticial inicial. Pequeños nódulos pulmonares bilaterales inespecíficos. Ateromatosis aortica.